TC de tórax

Hallazgos:
Cánula traqueal aproximadamente a 52mm de la carina, con aumento de las secreciones por sobre el balón. Estabilidad en tamaño del foco de condensación cavitado del lóbulo superior derecho, observando en este control menor contenido líquido y disminución del engrosamiento de su pared. Se han resuelto algunos de los focos de condensación adyacentes al aspecto posterior de esta lesión. Los restantes focos de condensación también han disminuido levemente en tamaño y/o densidad. No han aparecido nuevos focos de condensación. Leve derrame pleural bilateral, que ha aumentado discretamente. Atelectasias bibasales. Dilatación del tronco de la arteria pulmonar, sin cambios. En este estudio no angiográfico se identifican algunas imágenes en ramas de la arteria pulmonar para lóbulo medio y segmento basal anterior del lóbulo inferior derecho, que pueden corresponder a trombos o artefacto de flujo. Vías venosas bilaterales, las derechas con extremo distal en aurícula derecha y la izquierda en vena cava superior. Dilatación de las cámaras cardiacas derechas, sin cambios. Adenopatías paratraqueales e hiliares derechas de hasta 11 mm. Resto del examen sin cambios significativos.

Impresión diagnóstica:
Control de neumonía multifocal, con un foco de condensación cavitado estable. Los restantes focos de condensación muestran discreta disminución de tamaño y/o densidad. Leve aumento de derrame pleural bilateral. En este estudio no angiográfico se identifican imágenes en ramas de la arteria pulmonar para el lóbulo medio y segmento basal anterior derecho que son sospechosos de trombos aunque pueden corresponder a artefactos de flujo. Se sugiere control con AngioTc de tórax de estimarse necesario